Hallazgos:
Vía aérea principal permeable. No se observa imágenes de condensación. Enfisema pulmonar centrolobulillar bilateral. No se observa derrame pleural ni neumotórax. Aorta torácica y arteria pulmonar permeables y de calibre normal. Venas cava superior e inferior permeables y de calibre conservado. No se observa compresión de los vasos subclavios. Corazón de tamaño normal. Linfonodos mediastínicos e hiliares de tamaño normal. Prótesis mamarias bilaterales.

Impresión:
Enfisema pulmonar.